Informe de TC de tórax
Hallazgos: Árbol tráqueo- bronquial principal permeable. En el parénquima pulmonar no se observa nódulos, masas ni signos de enfermedad pulmonar intersticial. En mediastino no se demostró adenopatías. La aorta y la arteria pulmonar presentan calibre normal. Calcificaciones escasas en arterias coronarias. Corazón de tamaño normal. No observo alteraciones pericárdicas. La aorta torácica es de calibre normal. No observo derrame pleural.
Impresión: Ateromatosis coronaria. No observo otros hallazgos significativos.